Hallazgos: Examen técnicamente adecuado, con buena opacificación de la arteria pulmonar y sus ramas. No se observan defectos de llene en el árbol arterial pulmonar compatibles con trombos. Tronco de la arteria pulmonar de 23 mm de diámetro. Cámaras cardiacas de tamaño conservado, con relación VD/VI < 1. Grandes vasos mediastínicos de calibre normal. No se observan adenopatías mediastínicas. No se identifica derrame pleural. Pericardio sin alteraciones. Vía aérea principal permeable. Signos de progresión del compromiso pulmonar metastásico conocido, con crecimiento de los nódulos pulmonares bilaterales descritos en estudio previo, entre los cuales destacan una masa de 44 mm en el segmento lateral del lóbulo medio (previo 18 mm), otra de 45 mm en el segmento basal posterior izquierdo (previo 12 mm), y una masa de base subpleural de 47 mm en el segmento superior del lóbulo inferior izquierdo (previo 11 mm). Además, han aparecido múltiples nódulos pulmonares bilaterales, entre los cuales destacan un nódulo peri hiliar izquierdo de 25 mm (imagen 131), otro nódulo sólido de 19 mm en el segmento superior del lóbulo inferior derecho (imagen 130), y dos nódulos sólidos de 11 y 15 mm en el segmento apico-posterior del lóbulo superior izquierdo (imagen 83). Imagen cistoidea del segmento lingular superior de 13 mm, sin cambios (imagen 152). Esqueleto torácico sin lesiones infiltrativas evidentes. Reservorio de quimioterapia en región pectoral derecha con catéter con extremo distal en vena cava superior.
Impresión: Examen sin evidencia tromboembolismo pulmonar. Signos de progresión del compromiso pulmonar metastásico conocido, según lo descrito.